TC DE TÓRAX
HALLAZGOS: Árbol traqueo-bronquial principal permeable con bronquios segmentarios de pared engrosada. No se observan imágenes de condensación. Enfisema centrolobulillar y paraseptal moderado. En el segmento superior del lóbulo inferior izquierdo se observa un quiste con una imagen densa calcificada adyacente. Bandas atelectásicas basales derechas. Ascenso diafragmático derecho. Superficies pleurales y pericardio sin alteraciones. Corazón de tamaño normal. Grandes vasos mediastínicos de trayecto y calibre normales. El tronco de la arteria pulmonar mide 23 mm. No se observan linfonodos mediastínicos aumentados de tamaño, clips quirurgicos en mediastino anterior, sin evidencias de recidiva. Esqueleto torácico sin lesiones óseas destructivas.
IMPRESIÓN: Enfisema moderado. Bandas atelectásicas basales derechas, asociado a elevación diafragmática sugerente de paresia o parálisis.